Tomografía computada de tórax
Descripción de hallazgos: Vía aérea principal permeable. Extensa opacidad en vidrio esmerilado asociada a focos de consolidación con broncograma aéreo, limitado por la cisura, que compromete el lóbulo superior izquierdo. Bandas atelectásicas bibasales. Nódulo sólido de 4 mm en el segmento anterior del LSD. Se aprecian otros nódulos, todos menores a 4 mm, algunos de ellos calcificados. Leve derrame pleural bilateral. Silueta cardiaca de tamaño normal. Discreto derrame pericárdico. Vasos mediastínicos de calibre y trayecto conservados. Múltiples adenopatías paraaorticas, subaorticas, hiliares, subcarinales, paratraqueales, de hasta 15mm, algunas de ellas están calcificadas. Cambios degenerativos de columna dorsal.
Impresión: El compromiso del LSI puede tener un origen inflamatorio-infeccioso dado los antecedentes clínicos, sin embargo la presencia de extensas adenopatías mediastinicas, hiliares hace necesario descartar neoplasia por lo que se sugiere controlar (TC en 6 semanas). Derrame pleural bilateral, derrame pericárdico laminar. Nódulo sólido de naturaleza indeterminada en LSD.